Tomografía computada de tórax

Hallazgos:
Aorta torácica de calibre normal, con un diámetro de 37 mm en segmento ascendente y 30 mm descendente. Calcificación moderada de los tres vasos coronarios. No observo adenopatías. Corazón de tamaño normal. Tráquea y bronquios de calibre conservado. No observo masas ni nódulos pulmonares, tampoco signos de enfermedad intersticial.

Impresión:
Ateromatosis calcificada de las coronarias. No observo calcificaciones aórticas significativas.